TC DE TÓRAX
HALLAZGOS: Examen técnicamente adecuado, con buena opacificación de la arteria pulmonar y sus ramas. Defectos de lleno luminales centrales compatibles con trombos en las ramas de la arteria pulmonar para los segmentos basal posterior del lóbulo inferior derecho, para el segmento posteroapical del lóbulo superior izquierdo, para la língula y para los segmentos basales del lóbulo inferior izquierdo. Tronco de la arteria pulmonar de 20 mm de diámetro. Cámaras cardiacas con relación VD/VI < 1. Grandes vasos mediastínicos sin alteraciones. No se observan linfonodos mediastínicos aumentados de tamaño. Superficies pleurales y pericardio sin alteraciones. Árbol traqueo-bronquial principal permeable. Pulmones sin imágenes de condensación ni nódulos. Patrón en mosaico bilateral que impresiona de origen vascular. Atelectasia subsegmentaria basal izquierda y otra opacidad basal posterior izquierda que puede corresponder a una pequeño foco de infarto-hemorragia pulmonar. Esqueleto torácico sin lesiones traumáticas ni infiltrativas evidentes.
IMPRESIÓN: Tromboembolismo pulmonar agudo segmentaria bilateral, sin signos de sobrecarga del VD.